TC de tórax
Hallazgos: Se logra adecuado contraste a nivel de arteria pulmonar y ramas segmentarias. No se observan defectos de llene sugerentes de trombos. Arteria pulmonar a nivel de la bifurcación de calibre normal. Leve cardiomegalia. Escasa cantidad de líquido pericárdico. Grandes vasos mediastínicos de trayecto y calibre normal. Árbol tráqueo-bronquial principal permeable. Engrosamiento del intersticio peribroncovascular y septal bilateral simétrico, asociado a condensaciones perihiliares y bibasales. Derrame pleural bilateral de leve cuantía. No se observa linfonodos mediastínicos aumentados de tamaño. Esqueleto torácico sin lesiones destructivas. Incidentalmente se observa disminución de la densidad hepática.
Impresión: Examen sin evidencia para tromboembolismo pulmonar. Signos de edema pulmonar. Leve derrame pleural bilateral. Leve cardiomegalia.